Informe de TC de tórax
Hallazgos: Artefacto por movimiento deteriora la calidad de la imagen. Vía aérea principal permeable, tubo endotraqueal ubicado a 35 mm de la carina. Persiste condensación y atelectasia de ambos lóbulos inferiores y superiores, de similar magnitud que en estudio previo. No han aparecido nuevos focos de condensación, solo dos pequeños focos en vidrio esmerilado, periféricos, inespecíficos en el lóbulo superior. Enfisema pulmonar y nódulo pulmonar del lóbulo medio sin cambios respecto a examen previo. Moderado derrame pleural bilateral de leve mayor cuantía que en examen previo. Grandes vasos mediastínicos de trayecto y calibre conservado. Corazón de tamaño normal. No se observa derrame pericárdico. Ateromatosis aórtica y de arterias coronarias. No se observan linfonodos mediastínicos mayores de 10 mm. Catéteres venosos y sonda enteral sin cambios.
Impresión diagnóstica: Atelectasia y condensación de ambas bases sin cambios significativos. Moderado derrame pleural bilateral que ha aumentado levemente de cuantía. Resto del examen sin cambios significativos que consignar.